Informe de TC de tórax
Hallazgos: Árbol tráqueo-bronquial principal permeable, con tubo endotraqueal con extremo distal insinuado en bronquio fuente derecho. Pulmones reducidos de volumen a expensa de lóbulos inferiores, con extensos focos de condensación comprometiendo segmentos basales bilaterales Áreas de aumento de la atenuación en vidrio esmerilado de distribución centrolobulillar, especialmente en el aspecto posterior de los lóbulos superiores ni nódulos. No se observa derrame pleural. No se observa linfonodos mediastínicos aumentados de tamaño. Corazón de tamaño normal. Grandes vasos mediastínicos de trayecto y calibre normal. Dudoso trombo en vena yugular interna derecha. Catéter de hemodiálisis yugular izquierdo con extremo distal en aurícula derecha. Catéter venoso central subclavio izquierdo con su extremo distal en vena cava superior.
Impresión: Focos neumónicos bibasales con signos de diseminación endobronquial en lóbulos superiores. Imagen sugerente de trombo en vena yugular interna derecha.